Tomografía computada de tórax
Antecedentes: Enfermedad pulmonar intersticial.
Hallazgos: Tráquea y bronquios permeables. Signos de enfermedad pulmonar intersticial caracterizado por opacidades lineales irregulares y bronquiectasias por tracción de predominio inferior, mayor en el pulmón derecho. No se identifican focos de condensación, nódulos o signos de atrapamiento aéreo. Superficies pleurales normales. Aorta torácica de trayecto y calibre normal. Defectos de llene en el territorio vascular pulmonar bilateral compatible con trombos. El tronco de la arteria pulmonar de calibre conservado, mide 27 mm. Corazón con prominencia de las cavidades derechas. Linfonodos mediastínicos levemente aumentados de tamaño. Estructura ósea sin lesiones destructivas o infiltrativas. Quiste renal izquierdo
Impresión: Hallazgos compatibles con tromboembolismo pulmonar bilateral con signos sobrecarga derecha. Signos de enfermedad pulmonar intersticial con elementos de fibrosis, con patrón de probable neumonia intersticial usual.